TC DE TÓRAX
DESCRIPCIÓN DE HALLAZGOS: Examen técnicamente adecuado, con buena opacificación de la arteria pulmonar y sus ramas. Defecto de llene parcialmente oclusivo en la bifurcación para ramas subsegmentarias del segmento lingular superior y en la bifurcación para el segmento basal anteromedial del lóbulo inferior derecho compatibles con trombos. Tronco de la arteria pulmonar de calibre normal, mide de 27 mm de diámetro. Cámaras cardiacas de tamaño conservado, con relación VD/VI < 1. Grandes vasos mediastínicos sin alteraciones. No se observan linfonodos mediastínicos aumentados de tamaño. Superficies pleurales y pericardio sin alteraciones. Tráquea y bronquios principales permeables. Pulmones adecuadamente insuflados, sin imágenes de condensación. Nódulos pulmonares bilaterales, sin cambios significativos respecto a estudio previo. Nódulo mamario retroareolar izquierdo de 6 mm, sin cambios. Catéter reservorio de quimioterapia infraclavicular derecho con el extremo del catéter en la vena cava superior. Esqueleto tóracico sin lesiones de aspecto agresivo.
IMPRESIÓN DIAGNÓSTICA: Tromboembolismo pulmonar, de ramas segmentarias, sin signos de sobrecarga ventricular. Estabilidad de los nódulos pulmonares metastásicos, así como en tamaño de las adenopatías en cadena mamaria interna derecha. Resto del examen sin nuevos hallazgos de relevancia que consignar.